Hallazgos: Examen técnicamente adecuado, con buena opacificación de la arteria pulmonar y sus ramas. No se observan defectos de llene en el árbol arterial pulmonar compatibles con trombos. Tronco de la arteria pulmonar de 27 mm de diámetro. Cámaras cardiacas de tamaño conservado, con relación VD/VI < 1. Grandes vasos mediastínicos sin alteraciones. Ateromatosis aortocoronaria y de vasos supraaórticos. No se observan linfonodos mediastínicos aumentados de tamaño. Superficies pleurales y pericardio sin alteraciones. Árbol traqueo-bronquial principal permeable. Pulmones adecuadamente insuflados, sin imágenes de condensación. Retículo asociado a bronquiectasias por tracción de distribución subpleural bilateral y con gradiente craneocaudal, asociado a moderada cantidad de vidrio esmerilado en ambas bases, compatible con enfermedad pulmonar intersticial fibrosante. No se observan signos sugerentes de hemoptisis activa. Algunas bulas de hasta 18 mm en la língula y en el segmento superior del lóbulo inferior derecho. Esqueleto torácico sin lesiones.
Impresión diagnóstica: Examen sin evidencias de tromboembolismo pulmonar. Signos de enfermedad pulmonar intersticial difusa, con elementos de fibrosis, sin panalización. Considerar NSIP.. Ateromatosis aortocoronaria y de vasos supraaórticos. No se observan signos sugerentes de hemoptisis activa.